TOMOGRAFÍA COMPUTADA DE TÓRAX

HALLAZGOS:
Árbol traqueo-bronquial principal permeable. No se identifican imágenes de condensación ni nódulos sospechosos. Superficies pleurales y pericardio sin alteraciones. Grandes vasos mediastínicos de calibre y trayecto conservado. Corazón de tamaño normal. No se identifican linfonodos mediastínicos ni axilares aumentados de tamaño. Esqueleto torácico sin lesiones óseas traumáticas ni destructivas evidentes. Espondilosis dorsal multisegmentaria y nódulos de Schmörl, sin cambios.

IMPRESIÓN:
Estudio sin evidencias de diseminación intratorácica de primario conocido.